TC de tórax
Hallazgos: Signos de fundoplicatura, con el fondo gástrico ascendido a mediastino posterior. Gran dilatación esofágica proximal. No se observa paso del medio de contraste hidrosoluble administrado por vía oral hacia el cuerpo y antro gástrico. Existe llene con medio de contraste hidrosoluble del fondo gástrico plicado, localizado en situación anterior al esófago distal. Se observa además una gran colección periesofágica posterior que se llena con medio de contraste hidrosoluble y que llega hasta la altura del bronquio fuente izquierdo. No se logra identificar con exactitud el sitio de perforación del tubo digestivo. Corazón de tamaño normal. No se observa derrame pericárdico. Grandes vasos mediastínicos de trayecto y calibre normales. Ateromatosis cálcica aórtica. Árbol traqueo-bronquial principal permeable. Leve derrame pleural bilateral, mayor a izquierda, asociado a atelectasia de los segmentos basales del LII y atelectasias subsegmentarias en el LSI. Nódulo pulmonar de 16 mm en el segmento basal anterior del LID, con calcificaciones gruesas en su interior. Extenso enfisema de partes blandas de la pared torácica. Posición escoliótica de convexidad derecha.
Impresión: Control de cardiomiotomía y fundoplicatura. Signos de perforación esofágica o del fondo gástrico plicado ascendido al tórax, con colección líquida periesofágica posterior. Ausencia de paso de medio de contraste hidrosoluble administrado por vía oral hacia el cuerpo y antro gástrico, con gran dilatación esofágica proximal. Leve derrame pleural bilateral, mayor a izquierda, asociado a atelectasia de los segmentos basales del LII. Nódulo pulmonar en el LID, de aspecto benigno. Extenso enfisema de partes blandas de la pared torácica.